Hallazgos:
EPI en esclerodermia y sobreposición, con progresión funcional. Hallazgos. Tráquea y bronquios principales permeables. Densidades reticulares y en vidrio esmerilado de distribución periférica y de predominio basal, en ambos pulmonares, sin panal. Se aprecia evidente aumento con respecto a examen previo. Su extensión se estima en un 20%. Dilatación del esófago. No se observa linfonodos mediastínicos aumentados de tamaño. Corazón de tamaño normal. Pericardio fino.

Impresión diagnóstica:
EPD con patrón sugerente de NSIP que ha aumentado con respecto a examen previo..